TC de tórax

Hallazgos:
Se obtiene contraste adecuado de la arteria pulmonar y sus ramas secundarias. El tronco de la arteria pulmonar mide 2.7 cm de diámetro. No identifico defectos de llene sugerentes de trombo. Relación VD/VI menor a 1. Corazón aumentado de tamaño. Atelectasia del segmento apical del lóbulo superior derecho, en el lóbulo medio e ínsula. Derrame pleural bilateral, severo. Árbol traqueo bronquial principal permeable. Aorta de calibre normal. No observo linfonodos mediastínicos aumentados de tamaño.

Impresión:
Examen negativo para tromboembolismo pulmonar. Severo derrame pleural bilateral. Fenómenos atelectásicos bilaterales. Cardiomegalia.